Tomografía computada de tórax

Hallazgos:
Árbol tráqueo-bronquial principal permeable. Pulmones bien insuflados, sin focos de condensación. Nódulo de 2 mm en el segmento anterior del LSD. Nódulo de 2 mm en el segmento basal posterior del LII. No se observa derrame pleural. No se observa linfonodos mediastínicos aumentados de tamaño. Cámaras cardiacas de tamaño normal. Sin derrame pericárdico. Grandes vasos mediastínicos de trayecto y calibre normal. Placas de ateroma calcificados aórticos. Tiroides con imágenes nodulares en su espesor. Fibroadenoma calcificado de mama izquierda

Impresión diagnóstica:
Pequeños nódulos pulmonares de naturaleza indeterminada. Nódulos tiroideos.